Tomografía computada de tórax
Hallazgos: Vía aérea principal permeable. No se observa focos de condensación. Leve enfisema pulmonar centrolobulillar. Atelectasias bibasales. Nódulo paracisural derecho poligonal de 6 mm y nódulo subpleural en el segmento posterior del lóbulo superior derecho de 5 mm. Derrame pleural laminar bilateral. Grandes vasos mediastínicos permeables y de calibre conservado. Placas de ateroma parcialmente calcificadas aórticas y en troncos supraaórticos. Corazón de tamaño normal. No se observa derrame pericárdico. Linfonodos mediastínicos de tamaño normal. En la cabeza humeral derecha se observa una imagen lítica irregular, de márgenes escleróticos. Pequeñas calcificaciones en las partes blandas perihumerales derechas. También se observa pequeñas erosiones de margen esclerótico en el borde medial de la clavícula izquierda, asociado a leve aumento de volumen de las partes blandas adyacentes. Cambios de aspecto degenerativo acentuados en algunas articulaciones costotransversas.
Impresión: Derrame pleural laminar bilateral. Nódulos pulmonares derechos de naturaleza indeterminada. Leve enfisema pulmonar. Ateromatosis cálcica aórtica. Lesión lítica de la cabeza humeral derecha, inespecífica. Se sugiere complementar estudio con radiografía de hombro. Posible sinovitis esternoclavicular izquierda. Puede ser de utilidad complementar estudio con ultrasonido.